TC de tórax

Hallazgos:
Árbol traqueo-bronquial principal permeable. Pulmones sin imágenes de condensación. Nódulo de 3 mm en el segmento superior del LID (Imagen 156), nódulo de 5 mm en el LM (Imagen 215) y dos de 3 mm (Imagen 246 y 220) en el segmento basal anteromedial del LII. Superficies pleurales y pericardio sin alteraciones. Corazón de tamaño normal. Grandes vasos mediastínicos de trayecto y calibre normales. No se observa linfonodos mediastínicos aumentados de tamaño. Esqueleto torácico sin evidencia de lesiones traumáticas ni destructivas.

Impresión:
Pequeños nódulos pulmonares bilaterales, de carácter indeterminado.